TC de tórax
Hallazgos: Tráquea y bronquios principales permeables. Derrame pleural izquierdo leve con pequeños lóbulos en la región superior que ha disminuido en correspondencia con un de drenaje ubicado en la región media. Leve a moderado derrame derecho mayor que en estudio anterior. Atelectasia pasiva en el LID. Opacidades en vidrio esmerilado bilateral y foco de condensación en el lóbulo inferior izquierdo. A este lado la condensación tiene baja densidad lo que puede estar provocado por aspiración crónica previa a su cuadro actual. Nódulo pulmonar derecho sin cambios con aspecto de un hamartoma. Grandes vasos mediastínicos de calibre conservado. Se han instalado tubo de drenaje en el área de filtración y ha regresado en gran parte la colección a este nivel, persistiendo en la región posterior un poco de líquido y gas que forman un nivel Esofagostomía con sonda enteral con extremo infradiafragmático. Catéter venoso yugular derecho, con extremo en vena cava superior y trombo adyacente a su aspecto proximal. Acentuada escoliosis dorsal. Pequeños nódulos hipodensos tiroideos izquierdo. Malformación arteriovenosa en el lóbulo hepático derecho. Imagen focal hipodensa renal derecha de 17 mm de aspecto quístico.
Impresión diagnóstica: Colección mediastínica periesofágica de menor volumen que en estudio previo. Derrame pleural bilateral mayor a derecha. A izquierda asociado a un tubo de drenaje. Condensación pulmonar basal izquierda. Trombosis parcial de vena yugular derecha.